TOMOGRAFÍA COMPUTADA DE TÓRAX

DESCRIPCIÓN DE HALLAZGOS:
Traquea y bronquios permeables y de calibre normal. Parénquima pulmonar de estructura conservada, sin nódulos ni focos de consolidación. Superficies pleurales normales. Grandes vasos de configuración normal. La aorta ascendente mide 28 mm y la descendente 25 mm. La arteria pulmonar principal mide 24 mm. Corazón de tamaño normal. Linfonodos mediastínicos conservados. Catéter de quimioterapia con extremo insinuado en vena innominada.

IMPRESIÓN:
Examen sin evidencias de compromiso secundario intra torácico.